TC DE TÓRAX

HALLAZGOS:
Árbol traqueo bronquial principal permeable. El hallazgo principal lo constituyen múltiples opacidades nodulares de distintos tamaños, la mayoría pequeñas y con morfología en árbol en brote que comprometen los segmentos apical inferior del lóbulo superior derecho y apico posterior del lóbulo inferior izquierdo, en menor cantidad en los segmentos basales del lóbulo inferior izquierdo. En los lóbulos superiores las imágenes se asocian a un grado de distorsión de la arquitectura pulmonar y bandas parenquimatosas densas. Engrosamiento de las paredes bronquiales asociados a imágenes de impactación mucosa a nivel del lóbulo inferior izquierdo. No hay derrame pleural. En el mediastino hay linfonodos aumentados de tamaño a nivel de la ventana aorto pulmonar, de hasta 13 mm. La aorta y la arteria pulmonar son de calibre normal. Hay calcificaciones en las arterias coronarias. Corazón de tamaño normal. No hay derrame ni otras alteraciones pericárdicas. En los segmentos visibles del abdomen llama la atención la presencia de múltiples clips quirúrgicos en el área del cardias, y quiste renal derecho aparente simple.

IMPRESIÓN:
Hallazgos altamente sugerentes de infección por tuberculosis con diseminación broncógena.